DESCRIPCIÓN DE HALLAZGOS: Tráquea permeable. Distorsión y disminución de calibre del bronquio para el lóbulo superior derecho, con bronquios dilatados y engrosados hacia distal, asociado a algunos mucoceles Densidades lineales y bronquiectasias por tracción en el segmento apical del lóbulo superior derecho de aspecto cicatricial. Bronquiectasias el segmento superior del LID. Áreas de atenuación en mosaico en el pulmón derecho, más acentuadas en el lóbulo superior, que coinciden con áreas de atropamiento aéreo en imágenes en espiración. Grandes vasos mediastínicos de trayecto y calibre normales, con placas de ateroma parietales aórticas. Nódulos pulmonares bilaterales sin variaciones. No se observa focos de condensación. No se observa derrame pleural. No se observa linfonodos mediastínicos aumentados de tamaño. Corazón de tamaño normal. Calcificaciones en arterias coronarias. Esófago levemente aumentado de calibre, con contenido líquido-aéreo y suturas en su porción distal. Pequeñas imágenes hipodensas de 3 mm en el lóbulo tiroideo izquierdo.
IMPRESIÓN: Bronquiectasias en los segmentos mencionados asociadas a signos de enfermedad de la vía aérea pequeña. Cambios cicatriciales pulmonares derechos. Nódulos pulmonares derechos sin cambios. Ateromatosis aórtica y de arterias coronarias. Pequeños nódulos hipodensos tiroideos izquierdos.